Informe de TC de tórax
Hallazgos: Árbol traqueo bronquial principal permeable. Engrosamiento bronquial bilateral mayor a derecha. Traqueocele de la pared posterior a la altura de T4, sin signos de complicación. No se observan imágenes de condensación. Enfisema centrolobulillar y paraseptal mayor en la regiones superiores. Tenue opacidad en vidrio esmerilado de predominio centrolobulillar mayor en la regiones medias y superiores. En el pulmón derecho se observa una imagen nodular dependiente de la cisura menor, que mide 6 mm (imagen 192), de aspecto benigno. En lóbulo inferior derecho se observan dos imágenes nodulares que miden 4.1 y 4.3 mm. subpleurales en los segmentos basal anterior y basal lateral respectivamente (imagen 229 y 212). En pulmón izquierdo, en lóbulo superior, segmento lingular lateral se observan una pequeña opacidades nodulares agrupadas, engrosamiento bronquial y una pequeña atelectasia. En el lóbulo inferior izquierdo en segmento antero medial se observa nódulo de 4 mm (imagen 244). Superficies pleurales y pericardio sin otras alteraciones. Corazón de tamaño normal. Grandes vasos mediastínicos de trayecto y calibre normales. No se observan linfonodos mediastínicos aumentados de tamaño. Se observa un linfonodo axilar derecho de 11 mm. Nódulo mamario de 19 mm derecho. Esqueleto torácico sin lesiones traumáticas ni infiltartivas evidentes. Aorta abdominal con algunas calcificaciones parietales marginales.
Impresión: Enfisema pulmonar. Signos de bronquiolitis respiratoria. Signos inflamatorios bronquiales y pequeño foco inflamatorio distal en la língula. Pequeños nódulos pulmonares de naturaleza indeterminada. Nódulo mamario derecho.